Informe de TC de tórax
Hallazgos: Tráquea y bronquios principales permeables. Bronquiectasias cilíndricas en el segmento medial del lóbulo medio, con impactación mucosa distal. Pequeños nodulos pulmonares calcificados, de aspecto benigno. Pequeños linfonodos hiliares y mediastinicos subcarinales calcificados. Corazón de tamaño normal. No se observa derrame pleural ni pericárdico. Nódulo de 11 mm en polo superior de riñón derecho, de densidad de partes blandas.
Impresión: Bronquiectasias cilíndricas en lóbulo medio, con impactación mucoda distal. Nódulo renal derecho, de naturaleza indeterminada. Se suguiere tomografía computada de abdomen con contraste.